TOMOGRAFÍA COMPUTADA DE TÓRAX

DESCRIPCIÓN DE HALLAZGOS:
Tráquea y bronquios principales permeables. Impactaciones mucosas en la vía aérea distal del segmento posterior del lóbulo superior derecho. No se observan imágenes de condensación. Pequeños nódulos calcificados bilaterales menores a 4 mm, benignos. No se observa nódulos de carácter sospechoso. Bandas atelectásicas en segmento posterior de LSD y en língula. Superficies pleurales y pericardio sin alteraciones. No se observa adenopatías. Corazón de tamaño normal. Grandes vasos mediastínicos de trayecto y calibre normal. Esqueleto torácico sin lesiones infiltrativas ni traumáticas evidentes. Exostosis del quinto arco costal posterior derecho. Pequeños focos de enostosis en algunas vértebras dorsales bajas. Pequeña calcificación en pared vesicular y cálculos calcificados en su lumen.

IMPRESIÓN:
Tomografía computada de tórax sin hallazgos de significado patológico. Colelitiasis.